Descripción de hallazgos: Examen técnicamente adecuado, con buena opacificación de la arteria pulmonar y sus ramas. A nivel de la rama segmentaria del lóbulo inferior derecho se idéntica defecto de llene no oclusivo compatible con trombo. No se identifican otras imágenes sugerentes de trombos. Tronco de la arteria pulmonar de 27 mm de diámetro. Relación VD/VI < 1. Ambos valores en rango normal. Grandes vasos mediastínicos sin alteraciones. Linfonodos mediastínicos de tamaño normal. Corazón de tamaño normal. Superficies pleurales y pericardio sin alteraciones. Árbol traqueo-bronquial principal permeable. Pulmones adecuadamente insuflados, sin imágenes de condensación ni nódulos. Se observa defecto de 12 mm a nivel de la pared posterior medial del diafragma derecho, con herniación de tejido adiposo compatible con hernia de Bockdalek, sin signos de complicaciones. Esqueleto torácico sin lesiones.
Impresión diagnóstica: Hallazgos compatibles con tromboembolismo pulmonar de rama segmentaria del lóbulo inferior derecho. Hernia de Bockdalek derecha sin signos de complicaciones.